Tomografía computada de tórax

Hallazgos:
Examen limitado por adquisición en espiración y artefacto de movimiento respiratorio. Árbol traqueo bronquial principal permeable. Áreas de atenuación en mosaico y engrosamiento bronquial bilateral, de predominio en lóbulo superior izquierdo donde se observa además disminución del número de vasos y que corresponde a áreas de atrapamiento aéreo en fase espirativa. Opacidades lineales irregulares en el segmento lateral del lóbulo medio, centrales, peribroncovasculares, inespecíficas, no presentes en estudio previo. Nódulos calcificados de hasta 6 mm en el lóbulo superior izquierdo. Nódulo hiperdenso sin contraste, de 11 mm y 100 UH, que no realza con medio de contraste, en el segmento ápico posterior del lóbulo superior izquierdo, sin cambios, compatible con broncocele. Superficies pleurales y pericardio sin alteraciones. Tronco de la arteria pulmonar de 31 mm. Como variante anatómica la arteria carótida interna izquierda nace del tronco braquiocefálico. Resto de grandes vasos mediastínicos de trayecto y calibre normales. Corazón de tamaño normal. No se observan linfonodos mediastínicos aumentados de tamaño. Esqueleto torácico sin lesiones traumáticas ni infiltrativas evidentes.

Impresión:
Signos de bronquiolitis constrictiva. Leve dilatación del tronco de la arteria pulmonar.